INFORME DE TC DE TÓRAX

HALLAZGOS:
Numerosos nódulos pulmonares bilaterales. Prácticamente todos han aumentado discretamente de tamaño. A modo de ejemplo un nódulo en el segmento basal posterior del lóbulo inferior izquierdo medía 8 mm y actualmente mide 13 mm. Un nódulo del segmento basal posterior del lóbulo inferior derecho medía 7 mm y actualmente mide 11 mm de diámetro. Tenue aumento difuso de la densidad en ambos pulmones sin cambios significativos. No se observa linfonodos mediastínicos aumentados de tamaño. Grandes vasos mediastínicos sin alteraciones. Arbol traqueoprincipal permeable.

IMPRESIÓN DIAGNÓSTICA:
Control de Ca pulmonar con aumento de tamaño de la mayoría de las lesiones nodulares pulmonares existentes.